Informe de TC de tórax

Hallazgos:
Tráquea y bronquios principales permeables. Traqueocele en el aspecto postero lateral derecho, sin cambios. Persiste nódulo en el segmento medial del lóbulo medio, sin variaciones significativas (Imagen 140). No han aparecido nuevos nódulos pulmonares mayores de 3 mm. No se observan focos de condensación pulmonar. Atelectasia subsegmentaria lingular inferior, sin cambios. Tenues opacidades lineales subpleurales en regiones dependientes de ambas bases, que no desaparecen completamente en prono a derecha y no han variado respecto a estudio previo, inespecíficas. Superficie pleural y pericárdica sin alteraciones. Grandes vasos mediastínicos de calibre y trayecto conservados. Placas ateromatosas hipodensas parcialmente calcificadas en aorta. Corazón de tamaño normal. Escasas calcificaciones arteria coronaria derecha. No han aparecido linfonodos mediastínicos ni hiliares mayores de 10 mm. Reservorio de quimioterapia en región pectoral izquierda, con extremo distal del catéter en vena cava superior.

Impresión diagnóstica:
Pequeño nódulo pulmonar derecho estable. Ateromatosis aortocoronaria.